TC DE TÓRAX

HALLAZGOS:
Examen técnicamente adecuado, con buena opacificación de la arteria pulmonar y sus ramas. No se observan defectos de llene en el árbol arterial pulmonar compatibles con trombos. Tronco de la arteria pulmonar de 33 mm de diámetro. Cámaras cardiacas de tamaño conservado, con relación VD/VI < 1. Grandes vasos mediastínicos sin alteraciones. No se observan linfonodos mediastínicos aumentados de tamaño. Linfonodos calcificados. Superficies pleurales basales con algunas placas pleurales calcificadas, sin derrame pleural. No se identifica líquido pericárdico. Árbol traqueo-bronquial principal permeable. Bronquiectasias por tracción de ambos segmentos apicales y del segmento medial del lóbulo medio. Pequeños quistes o enfisema paraseptal bilateral. Persisten las áreas en vidrio esmerilado multifocales bilaterales, actualmente con mayor compromiso en ambos ápices pulmonares especialmente a derecha donde existen áreas de atrapamiento aéreo dando una morfología "en queso de cabeza". Resolución parcial del foco de condensación basal izquierdo. Persisten las imágenes micronodulares de distribución aleatoria, algunas de ellas con patrón de "árbol en brote". Nódulo sólido lobulado del segmento basal inferior derecho de 11 mm (imagen 271), que no era evidente en estudio previo. Esqueleto torácico sin lesiones.

IMPRESIÓN:
Examen sin evidencia de tromboembolismo pulmonar. Signos compatibles con enfermedad pulmonar difusa, considerar neumonitis por hipersensibilidad crónica. Bronquiolitis que pueden corresponder a fenómeno inflamatorio - infeccioso de la vía aérea pequeña. Aparición de nódulo sólido basal inferior derecho.